Descripción de hallazgos:
Árbol traqueobronquial principal permeable. Han aparecido múltiples opacidades en vidrio esmerilado peribroncovasculares y periféricas, que compromete todo los lóbulos pulmonares, asociado a focos de condensación y bandas parenquimatosas. Pequeño lóculo residual de derrame pleural basal derecho. No se observa derrame pleural izquierdo. Corazón de tamaño normal. No se observan derrame pericárdico. Grandes vasos mediastínicos de calibre normal. Pequeñas placas de ateroma calcificadas en arco aórtico. Adenopatía paratraqueal superior derecha y paraaórtica de hasta 10 mm. En el esqueleto torácico no se observan lesiones óseas destructivas. Alteración de la densidad ósea de la columna, con mayor esclerosis de las plataformas vertebrales, sugerente de osteodistrofia renal.

Impresión:
Neumopatía multifocal, con hallazgos altamente sospechosos de neumonía por COVID 19. Pequeño derrame pleural loculado residual basal derecho. Adenopatías mediastínicas. Mínima ateromatosis aórtica.